Tomografía computada de tórax
Hallazgos: Árbol traqueo-bronquial principal permeable. Pulmones adecuadamente insuflados, sin imágenes de condensación ni nódulos. Superficies pleurales y pericardio sin alteraciones. Corazón de tamaño normal. Prótesis valvular aórtica. Grandes vasos mediastínicos de trayecto y calibre normales. Catéter venoso central subclavio izquierdo con extremo distal en vena cava superior. Reservorio de quimioterapia en tejido subcutáneo de la pared torácica superior izquierda. No se observan linfonodos mediastínicos aumentados de tamaño. Esqueleto torácico sin lesiones de aspecto agresivo. Suturas metálicas en esternón.
Impresión: Examen sin hallazgos patológicos